Informe de TC de tórax
Descripción de hallazgos: Tráquea y bronquios principales permeables. Leve engrosamiento de las paredes bronquiales. Vasos mediastínicos de trayecto y calibre conservados. Tronco de arteria pulmonar mide 27 mm. El foco de condensación en el segmento basal posterior del lóbulo inferior derecho ha disminuido significativamente de tamaño respecto a estudio previo. No se observa nódulos pulmonares de aspecto sospechoso. No se observa aparición de derrame pleural. Corazón de tamaño normal. No se observa derrame pericárdico. No se visualiza linfonodos mediastínicos aumentados de tamaño, disminución de tamaño de las adenopatías hiliares derechas. Esqueleto torácico sin lesiones traumáticas ni destructivas.
Impresión: Foco de condensación basal derecho de franca disminución de tamaño respecto a estudio previo.